Informe de TC de tórax

Hallazgos:
Tráquea y vía aérea principal permeable. Grandes vasos mediastínicos de trayecto y calibre normal. Arteria pulmonar de calibre normal, mide 2,7 cm. Numerosos nodulos pulmonares menores de 3 mm de diametro en ambos pulmones, distribuidos fundamentalmente en los lobulos superiores.. No se evidencia derrame pleural ni neumotorax. Linfonodos mediastínicos paracardiacos aumentados de tamaño, el mayor de 2,4 cm. Linfonodos mediastínicos de la cadena mamaria interna aumentados de tamaño (9 y 10 mm). Corazón de tamaño normal, con adecuada relación entre las cámaras.

Impresión:
Adenopatías mediastinicas. Pequeños nodulos pulmonares bilaterales de naturaleza indeterminada.